TOMOGRAFÍA COMPUTADA DE TÓRAX

HALLAZGOS:
Se obtuvo adecuada representación tanto de territorio aórtico como de la arteria pulmonar y sus ramas. La aorta torácica presenta calibre normal, y presenta leve ateromatosis del tercio medio de la aorta descendente, caracterizada por placas ateromatosa finas calcificadas de superficie regular. Los troncos supraaórticos emergen de manera habitual, sin estenosis ni oclusión de su trayecto valorable. No hay calcificación significativa de la aorta descendente. Diminutas calcificaciones en el arco aórtico, donde tampoco se verifica placas no calcificadas. Los cortes que incluyen abdomen muestran moderada calcificación de la aorta y sus ramas principales, sin mostrar estenosis significativa hasta donde es valorable. Arteria pulmonar de calibre normal. Adecuada permeabilidad de las ramas hasta el nivel segmentario. No observo adenopatías mediastínicas. Corazón levemente aumentado de tamaño. Calcificación severa de los tres vasos coronarios. Arbol tráqueo bronquial principal permeable. Opacidades lineales del lóbulo inferior derecho de aspecto cicatricial, asociado a disminución de volumen. No observo derrame pleural. Los cortes que incluyen abdomen demuestran signos de daño hepático crónico. También se observan algunas imágenes calcificadas intravesiculares sugerentes de colelitiasis.

IMPRESIÓN:
Leve ateromatosis calcificada de la aorta descendente. Ateromatosis coronaria. Signos de daño hepático crónico, colelitiasis.